Tomografía computada de tórax
Hallazgos: Árbol traqueo-bronquial principal permeable. Engrosamiento de las paredes bronquiales en forma difusa. Tenues opacidades nodulares en vidrio esmerilado centrolobulillares de predominio biapical. Nódulo en vidrio esmerilado de 4 mm en segmento lateral del LM. No se observa focos de condensación. Superficies pleurales y pericardio sin alteraciones. Corazón de tamaño normal. Grandes vasos mediastinicos de calibre conservado. No se observan linfonodos mediastínicos aumentados de tamaño. Tampoco se identifican lesiones óseas de aspecto agresivo.
Impresión diagnóstica: Signos inflamatorios de la vía aérea. Pequeño nódulo en vidrio esmerilado en lóbulo medio (Lung-RADS 2).